Hallazgos: Árbol tráqueo-bronquial principal permeable. Grandes vasos mediastínicos de trayecto. La aorta ascendente mide 43 mm. Ateromatosis cálcica de la aorta y arterias coronarias. Opacidades reticulares y en vidrio esmerilado, periféricas, bilaterales, sin predominio craneocaudal, asociado a elementos de fibrosis dado por bronquiolectasias por tracción. Nódulo sólido de 3 mm. en la periferia del segmento superior del LID, otro nódulo de similares características en la periferia del segmento posterior del LSD. No se observa derrame pleural. No se observa linfonodos mediastínicos aumentados de tamaño. Corazón aumentado de tamaño. Stents en arteria coronaria derecha. Cambios degenerativos de la columna dorsal.
Impresión: Enfermedad intersticial difusa con elementos de fibrosis, sin patrón típico de UIP. Nódulos pulmonares derechos de naturaleza indeterminada. Dilatación leve de aorta ascendente. Ateromatosis aortica y de arterias coronarias. Cardiomegalia.